Tomografía computada de tórax
Descripción de hallazgos: Vía aérea central principal permeable. Escasas secreciones en tráquea. Engrosamiento bronquial difuso, mayor hacia los lóbulos inferiores. Campo pulmonar izquierdo adecuadamente insuflado, sin focos de condensación. Pequeño nódulo de 3 mm apical izquierdo (imagen 63). Consolidación casi completa del lóbulo inferior izquierdo y lóbulo medio, con algunas áreas de realce heterogéneo del parénquima pulmonar colapsado. En lóbulo medio se identifica incluso un área de menor realce de morfología nodular de 27 mm. Pequeños focos de de condensación peribroncovasculares en el escaso parénquima insuflado del segmento basal posterior del lóbulo inferior derecho. Engrosamiento de los septos del pulmón derecho y escasos nódulos de hasta 5mm. Corazón aumentado de tamaño, marcada dilatación de ambas aurículas. Prótesis mecánica en posición mitral. Calcificaciones coronarias. Aorta torácica de calibre conservado, con leve moderada ateromatosis calcificada. Troncos vasculares supraaórticos elongados, permeables, con algunas calcificaciones parietales. Dilatación del tronco de la arteria pulmonar que alcanza 39 mm a nivel de la bifurcación. Vía venosa subclavia izquierda, con extremo distal del catéter en vena cava superior. Reservorio de quimioterapia región pectoral izquierda, con extremo distal de su catéter insinuado en vena cava superior. Marcapaso en región pectoral derecha extremos distales de los electrodos en aurícula y ventrículo derechos. Moderado a severo hidroneumotórax derecho, con signos de loculación y niveles hidroaéreos. Los lóculos de mayor tamaño se ubican en el aspecto basal y posterior del campo pulmonar derecho. En el espesor del lóculo basal se identifica contenido de mayor densidad, posiblemente hemático. Asocia engrosamiento de la pleura, de aspecto irregular y nodular hacia el hemitórax superior. Pericardio fino, sin derrame. Masa o conglomerado de adenopatías en hilio derecho, con centro hipodenso posiblemente necrótico, que mide 63 x 41 x 55 mm y determina leve estenosis del bronquio fuente derecho. Esqueleto torácico sin lesiones agresivas evidentes. Cambios degenerativos en columna dorsal. Cerclajes esternales en línea media, continuos. Electrodos de estimulación epicárdicos abandonados en el tórax. Mastectomía derecha. Ascitis, con algunos signos que sugieren loculación del líquido perihepático. Signos de daño hepático crónico.
Impresión: Moderado a severo hidroneumotórax derecho loculado y con leve contenido hemático. Imágenes de condensación y realce heterogéneo de los lóbulos del pulmón derecho. Masa - conglomerado adenopático de aspecto neoplásico en hilio pulmonar derecho. Engrosamiento irregular pleural derecho, que pudiera corresponder a compromiso secundario. Engrosamiento septal del pulmón derecho, a considerar congestión linfática o menos probable linfangitis carcinomatosa. Pequeños nódulos pulmonares bilaterales, indeterminados. Cardiomegalia, con marcada dilatación de biauricular. Cambios postquirúrgicos de reemplazo valvular mitral con prótesis mecánica. Ateromatosis aórtica , coronaria y de troncos supraaórticos. Mastectomía derecha. Ascitis con signos de loculación del líquido perihepático, que se sugiere evaluar en forma dirigida. Daño hepático crónico.